Informe de TC de tórax

Hallazgos:
Se logra adecuado contraste a nivel de arteria pulmonar y ramas segmentarias. Se observa un defecto de llene periférico sugerente de trombo en la porción distal de la arteria pulmonar izquierda con extensión a ramas segmentarias anterior, apicoposterior y lingular del lóbulo superior y ramas segmentarias basales del lóbulo inferior ipsilaterales. Arteria pulmonar a nivel de la bifurcación de calibre normal. Cámaras cardiacas de tamaño normal, sin desviación de septo y con relación VD/VI menor a 1. Árbol tráqueo-bronquial principal permeable. Pulmones bien insuflados, sin imágenes de condensación ni nódulos. No se observa derrame pleural. Grandes vasos mediastínicos de trayecto y calibre normal. No se observa linfonodos mediastínicos aumentados de tamaño.

Impresión diagnóstica:
Signos de tromboembolismo pulmonar de la porción distal de la arteria pulmonar izquierda y de ramas segmentarias del lóbulo superior e inferior, sin signos de sobrecarga del ventrículo derecho.